Tomografía computada de tórax

Hallazgos:
Artefacto de movimiento que limita parcialmente el estudio. Vía aérea central permeable. Bronquiectasias por tracción apicales y anteriores del LSD. Leve engrosamiento difuso de las paredes bronquiales. No se observa focos de condensación ni nódulos sospechosos. Resolución prácticamente total de los focos neumónicos visualizados previamente. Bandas parenquimatosas retráctiles de aspecto fibrocicatricial en segmento apical y anterior del LSD sin cambios. Leve engrosamiento septal apical bilateral y en ambas bases. Tenue vidrio esmerilado central. Dilatación de AI. Calcificaciones coronarias. Pericardio fino. Grandes vasos mediastínicos y supraaórticos elongados, de calibre normal. Placas calcificadas parietales aórticas. Adenopatía epipericárdica y retrocural izquierda de 14 mm, sin cambios. No se observa otras adenopatías en mediastino. No han aparecido lesiones óseas de aspecto agresivo. Fractura antigua no consolidada del cuerpo esternal. Fracturas por insuficiencia con marcada disminución de altura de cuerpos vertebrales T6, T7 y desde T12 a L2. Secuelas de fracturas costocondrales bilaterales. Todas sin cambios.

Impresión diagnóstica:
Signos de congestión pulmonar leve y derrame pleural laminar derecho. Resolución prácticamente completa de los focos neumónicos descritos previamente. Adenopatías retrocural y epipericárdica de similar tamaño. Dilatación auricular izquierda. Resto sin cambios significativos que consignar.